TC de tórax

Descripción de hallazgos:
Se obtiene contraste adecuado de arteria pulmonar y sus ramas. Los defectos de llene en rama de segmento ápico posterior del lóbulo superior izquierdo y segmento anterior de este lóbulo ya no son visibles. El tronco de la arteria pulmonar se observa de calibre normal. Cámaras cardíacas de tamaño normal. Relación ventrículo derecho - ventrículo izquierdo menor a 1. Árbol traqueo bronquial principal permeable. No se observa linfonodos mediastínicos aumentados de tamaño. Insuflación pulmonar adecuada. No se observa focos de condensación. No se observa derrame pleural. Drenaje venoso anómalo de una rama del lóbulo superior izquierdo que desemboca en el tronco venoso braquiocefálico izquierdo.

Impresión:
Examen negativo para tromboembolismo pulmonar. Drenaje venoso anómalo del lóbulo superior izquierdo.